Tomografía computada de tórax

Hallazgos:
Árbol tráqueo-bronquial principal permeable. Pulmones adecuadamente insuflados, sin imágenes de condensación. Atelectasia subsegmentaria basal izquierda. No se observa áreas de atrapamiento aéreo. Superficies pleurales y pericardio sin alteraciones. Corazón de tamaño normal. Grandes vasos mediastínicos de calibre y trayecto conservado. No se observa linfonodos mediastínicos aumentados de tamaño. Esqueleto torácico sin lesiones óseas infiltrativas evidentes.

Impresión:
Examen sin hallazgos significativos.